Tomografía computada de tórax
Hallazgos: Árbol tráqueo-bronquial principal permeable. Tubo traqueal con extremo distal a 1,8cm de la carina. Grandes vasos mediastínicos de trayecto y calibre normal. Pulmones bien insuflados, sin nódulos. Focos de condensación en segmentos posterior y ápicoposterior de LID y LII respectivamente. Se observan otros focos con signos de disminución de volumen en ambos lóbulos inferiores. No se observa derrame pleural ni neumotórax. No se observa linfonodos mediastínicos aumentados de tamaño. Corazón de tamaño normal.
Impresión: Condensaciones y atelectasia parcial de ambos lóbulos inferiores. Focos de condensación en segmentos posterior y ápicoposterior de ambos lóbulos superiores.